TC de tórax

Hallazgos:
Vía aérea principal permeable. No se observa condensaciones. Atelectasia parcial de los lóbulos inferiores. Líquido pleural laminar bilateral. Pequeños nódulos de 3 mm en el segmento anterior del lóbulo superior derecho (102) y en el segmento basal anteromedial del lóbulo inferior izquierdo (158). No se observa nódulos de morfología sospechosa. Grandes vasos mediastínicos permeables y de calibre normal. Placas de ateroma parcialmente calcificadas parietales aórticas y en troncos supraaórticos. Corazón levemente aumentado de tamaño, con dilatación apical del VI. No se observaron adenopatías. Sin lesiones óseas de carácter agresivo.

Impresión:
Atelectasias bibasales. Ateromatosis aórtica.